Hallazgos:
Tráquea y bronquios principales permeables. Atelectasia cicatricial del LSD. Numerosos nódulos en ambos campos pulmonares, predominantemente subpleurales. Los de mayor tamaño se ubican en: Segmento basal anterior de 14 mm en el plano transversal. Língular inferior de 20 mm. Basal lateral derecho de 14 mm. Adenopatías hiliares bilaterales con una masa en hilio izquierdo de 53 x 31 mm que invade la vena pulmonar superior izquierda y determina estenosis de la rama del LSI de la arteria pulmonar. Calcificaciones parietales aórticas y de arterias coronarias. Corazón de tamaño normal. No se observa derrame pericárdico. Derrame pleural derecho marginal. Placas pleurales cálcicas. Estructura ósea sin lesiones destructivas.

Impresión diagnóstica:
Nódulos pulmonares bilaterales de aspecto metastásico. Adenopatías hiliares bilaterales con una masa a izquierda con compromiso vascular. Discreto derrame pleural derecho.